Tomografía computada de tórax

Antecedentes:
Neoplasia tiroidea operada.

Hallazgos:
Tráquea y bronquios permeables. No se observan focos de condensación o nódulos mayores de 3 mm. Superficies pleurales normales. Aorta torácica y arteria pulmonar de calibre conservado. Corazón de tamaño normal. No se observan adenopatías hiliares o mediastínicas. Linfonodos cervicales inferiores y axilares de tamaño normal. Estructura ósea sin lesiones destructivas o infiltrativas.

Impresión:
Examen sin hallazgos sugerentes de diseminación en el tórax